Tomografía computada de tórax

Hallazgos:
Árbol tráqueo-bronquial principal permeable. Grandes vasos mediastínicos de trayecto y calibre normal. condensaciones en ambos lobulos inferiores y lingula. Leve derrame pleural bilateral. No se observa linfonodos mediastínicos aumentados de tamaño. Corazón de tamaño normal.

Impresión diagnóstica:
condensacionesen ambos lobulos inferiores y lingula. Leve derrame pleural bilateral.